TC de tórax

Descripción de hallazgos:
Árbol tráqueo-bronquial principal permeable. Grandes vasos mediastínicos de trayecto y calibre normal. No se observa linfonodos mediastínicos aumentados de tamaño. Nodulo de 6 mm de diámetro en el segmento superior del LII. Finas bandas atelectásicas en las bases pulmonares. No se observa derrame pleural. Corazón de tamaño normal. Discreto aumento de tamaño de la glandula tiroídeo

Impresión diagnóstica:
Nodulo pulmonar de naturaleza indeterminada. Bocio